TC de tórax

Hallazgos:
No se observan defectos de llene en el árbol arterial pulmonar compatibles con trombos. Tronco de la arteria pulmonar de 17 mm de diámetro. Cámaras cardiacas de tamaño conservado, con relación VD/VI < 1. Grandes vasos mediastínicos sin alteraciones. No se observan linfonodos mediastínicos aumentados de tamaño. Superficies pleurales y pericardio sin alteraciones. Árbol traqueo-bronquial principal permeable. No se observan imágenes de condensación ni nódulos mayores de 4mm. Atelectasias subsegmentarias bibasales y en la língula. Se observan rasgos de fractura en el 6° y 7° arcos costales anteriores izquierdos. Lesión focal hipodensa en el lóbulo hepático izquierdo de 21mm.

Impresión:
Examen sin evidencias de tromboembolismo pulmonar. Fracturas en el 6° y 7° arco costal anterior izquierdo. Atelectasias subsegmentarias bibasales y en la língula. Lesión focal hepática que se sugiere evaluar en forma dirigida.